Informe de TC de tórax

Hallazgos:
Árbol tráqueo-bronquial principal permeable. No se observan imágenes de condensación. Atelectasia del segmento basal anterior del lóbulo inferior derecho. Aumento en el número y tamaño de los numerosos nódulos pleurales, mediastínicos y cisurales derechos conocidos. A modo de ejemplo, el nódulo pleural ubicado en relación al lóbulo superior derecho mide actualmente 48 x 47 mm y antes medía 42 x 40 mm, y los múltiples nódulos paracardiacos derechos actualmente alcanzan un espesor de 63 mm y antes medían 39 mm. Las lesiones del mediastino superior impresionan contactar la pared anterior de la aorta ascendente en aproximadamente 150º, sin compromiso de su lumen, aumentan de 50 a 80 mm en el eje tranversal. Leve derrame pleural derecho, de similar cuantía, con signos de pleurodesis. Corazón de tamaño normal. Pericardio en contacto con las lesiones descritas. Compresión parcial del origen de la vena pulmonar superior derecha por las lesiones descritas, no presente en el estudio previo. El resto de los grandes vasos mediastínicos presentan trayecto y calibre normales. Aumento de tamaño de las adenopatías hiliares y paracardiacas derechas, que alcanzan los 18 mm de eje menor. Esqueleto torácico sin lesiones de carácter agresivo. Se ha hecho evidente la presencia de invasión en la pared torácica, particularmente en el séptimo arco intercostal derecho. Hacia anterior se observa un nódulo subcutáneo profundo izquierdo que ha aumentado de tamañode 7 a 14 mm en el eje menor. Reservorio de quimioterapia en la región pectoral derecha, con el extremo distal del catéter en la unión cavo-atrial. Nódulos tiroideos bilaterales de hasta 33 mm, sin cambios.

Impresión:
Progresión del compromiso nodular pleural y mediastínico del mesotelioma conocido, con aumento del número y tamaño de los nódulos, las que contactan la aorta ascendente sin compromiso de su lumen y comprimen parcialmente la vena pulmonar inferior derecha. Adenopatías hiliares y paracardiacas derechas, de mayor tamaño. Leve derrame pleural derecho, de similar cuantía. Signos de invasión de la pared torácica. Resto del examen sin cambios significativos.